Tomografía computada de tórax
Hallazgos: Árbol traqueo-bronquial principal permeable. El nódulo del segmento anterior del LSD corresponde a un cruce vascular. El nódulo del segmento basal lateral del LID, mide 6 mm (Imagen 190), igual que en exámenes anteriores. A izquierda, los nódulos del segmento anterior del LSI (Imagen 96), basal lateral del LII y basal posterior del LII (Imagen 224) miden 2 y 5 mm, son similares a examen previo. El nódulo alargado de 9 mm en la cisura mayor derecha, con aspecto de linfonodo intrapulmonar, no presenta cambios significativos. No se observa nuevos nódulos. Pequeña opacidad en vidrio esmerilado peribroncovascular de 7 mm en el segmento apical del lóbulo superior derecho (imagen 119), no presente en examen previo. Discreto enfisema pulmonar, de predominio paraseptal y apical. No se observa focos de condensación, derrame pleural ni pericárdico. Corazón de tamaño normal. Grandes vasos mediastínicos de trayecto y calibre normales, con ateromatosis cálcica de la aorta. En aorta descendente algunas placas hipodensas ulceradas. No se observa linfonodos mediastínicos aumentados de tamaño. Múltiples lesiones óseas osteoblásticas. Artrodesis con tornillos transpediculares de los segmentos vertebrales dorsales medios e inferiores. Catéter central izquierdo con extremo distal en vena cava superior.
Impresión: Nódulos pulmonares bilaterales de naturaleza indeterminada, similares a examen previo. Aparición de pequeña opacidad en vidrio esmerilado en el lóbulo superior derecho, que puede ser origen inflamatorio. Metástasis óseas conocidas, con artrodesis de columna dorsal. Leve enfisema pulmonar. Ateromatosis aórtica.